Informe de TC de tórax
Hallazgos: Tráquea y bronquios principales permeables. Impactación mucosa en bronquios basales para lóbulo inferior derecho. Severo enfisema pulmonar bilateral de predominio en lóbulos superiores. Focos de condensación y áreas de vidrio esmerilado multifocales derechas, de predominio en lóbulos medio e inferior. Pequeños nódulos pulmonares bilaterales dispersos, menores de 5 mm, muy posiblemente impactaciones mucosas de la vía aérea pequeña. No se aprecian nódulos de aspecto sospechoso. Superficies pleurales lisas. No se observa derrame pleural. Hipertrofia ventricular izquierda. Grandes vasos del mediastino de calibre normal, permeables. Tronco arterial pulmonar de 28 mm de diámetro transverso. Ateromatosis cálcica aortocoronaria y de troncos supraaórticos. Adenopatías hiliares derechas y subcarinales de hasta 13 mm, posiblemente reactivas. Esqueleto torácico sin lesiones traumáticas ni destructivas. En imagen de abdomen superior se ve un nódulo en la glándula suprarrenal izquierda, que no ha variado con respecto a estudio previo, posiblemente adenoma.
Impresión: Severo enfisema pulmonar complicado con neumonía multifocal derecha. Adenopatías hiliares derechas y subcarinales, posiblemente reactivas. Hipertrofia ventricular izquierda. Ateromatosis aortocoronaria y troncos supraaórticos.